Informe de TC de tórax

Hallazgos:
Vía aérea principal permeable. Persisten pequeñas opacidades nodulares en vidrio esmerilado en ápices pulmonares menores de 5 mm (imágenes 82, 95 y 97). No han aparecido nuevos nódulos. No se observan focos de condensación. Reexpansión parcial de las bandas parenquimatosas subpleurales de lóbulos inferiores. No se observa derrame pleural ni pericárdico. Corazón de tamaño normal. Grandes vasos mediastínicos de trayecto y calibre normales. Reservorio de quimioterapia en región pectoral derecha, con extremo distal de catéter en unión cavo-atrial. No se observa linfonodos aumentados de tamaño. Nódulos mamarios bilaterales de 6 mm a derecha y 9 mm a izquierda, sin cambios significativos de tamaño. Nódulos hipodensos de hasta 18 mm en lóbulo tiroideo derecho y una pequeña calcificación en lóbulo izquierdo sin cambios. Esqueleto torácico sin lesiones de aspecto agresivo.

Impresión diagnóstica:
Nódulos bilaterales estables. Resto sin cambios significativos consignar.